Tomografía computada de tórax

Hallazgos:
Árbol traqueo-bronquial principal permeable. Pequeño divertículo traqueal posterolateral derecho. No se observa imágenes de condensación ni nódulos mayores de 5 mm. No se observa derrame pleural ni pericárdico. Discreto engrosamiento septal liso los lóbulos superiores, de aspecto congestivo. Corazón de tamaño normal. Grandes vasos mediastínicos de calibre y trayecto normales. No se observa linfonodos mediastínicos aumentados de tamaño. Esqueleto torácico sin lesiones traumáticas o infiltrativas evidentes.

Impresión diagnóstica:
Sin hallazgos de significado patológico específico.